TOMOGRAFÍA COMPUTADA DE TÓRAX

HALLAZGOS:
Árbol tráqueo-bronquial principal permeable. Pulmones sin imágenes de condensación ni nódulos sospechosos. No se observa derrame pleural. No se observa linfonodos mediastínicos aumentados de tamaño. Corazón de tamaño normal. Grandes vasos mediastínicos de trayecto y calibre normal. Hernia hiatal con ascenso del fondo y cuerpo gástrico. Esqueleto óseo sin lesiones destructivas. Leve cambios degenerativos. Nódulo tiroideo derecho mal delimitado de 17 mm.

IMPRESIÓN:
Hernia hiatal por deslizamiento. Nódulo tiroideo.